Informe de TC de tórax

Hallazgos:
Vía aérea principal permeable. No se observa focos de condensación. Pequeños nódulos pulmonares bilaterales, el mayor de 4 mm en el segmento lateral del lóbulo medio, que no han variado en número ni tamaño respecto a examen previo. No se observa derrame pleural. Grandes vasos mediastínicos de calibre y trayecto normales. Corazón de tamaño normal. Linfonodos mediastínicos de tamaño normal. Cambios de aspecto post quirúrgico en esófago distal, con signos de esófago-entero anastomosis.

Impresión:
Pequeños nódulos pulmonares bilaterales, sin cambios respecto a examen previo.